Informe de TC de tórax

Antecedentes clínicos:
No mencionadas en la orden médica. Paciente refiere estudio puntos.

Hallazgos:
Tráquea y bronquio principal permeables. Algunas secreciones traqueales y leve engrosamiento bronquial. No se identifican imágenes condensación ni nódulos pulmonares sospechosos mayores de 4 mm. Banda parenquimatosa basal izquierda, aspecto cicatricial. Superficies pleurales y pericardio sin alteraciones. Grandes vasos mediastínicos de calibre y trayecto conservado. El tronco arteria pulmonar mide 27 mm. Finas calcificaciones en el arco aórtico. Corazón de tamaño conservado de forma global, con leve crecimiento de la aurícula derecha. No se identifican adenopatías mediastínicas. Pequeño linfonodo paracardíaco derecho de 5 mm, inespecífico. Esqueleto torácico sin lesiones agresivas evidentes. Cambios degenerativos en columna dorsal. Glándula tiroides algo aumentada tamaño.

Impresión:
Discretos cambios inflamatorios de la vía aérea. Mínima ateromatosis aórtica. Signos de crecimiento auricular derecho.